INFORME DE TC DE TÓRAX
HALLAZGOS: Árbol tráqueo-bronquial principal permeable. Pulmones adecuadamente insuflados, sin imágenes de condensación. No han aparecido nódulos de aspecto sospechoso. Granulomas calcificados de hasta 3 mm en el segmento basal lateral del LID y en la región apical izquierda, sin cambios. Superficies pleurales y pericardio sin alteraciones. Corazón de tamaño normal. Grandes vasos mediastínicos de trayecto y calibre normales. Como variante anatómica la arteria vertebral izquierda nace del arco aórtico. Finas calcificaciones parietales aórticas. No se observa linfonodos mediastínicos aumento de tamaño. Esqueleto torácico sin lesiones de aspecto agresivo evidentes. Reservorio de quimioterapia en la región pectoral derecha, con extremo distal del catéter en vena cava superior.
IMPRESIÓN: Estudio sin evidencia de diseminación en el tórax. Leve ateromatosis aórtica.